Tomografía computada de tórax
Hallazgos: Árbol tráqueo-bronquial principal permeable. Grandes vasos mediastínicos de trayecto y calibre normal. Pulmones bien insuflados, sin imágenes de condensación. Nódulo sólido de 7 mm en segmento lateral de LMD. Se observan otros nódulos de 3 mm o menos, algunos de ellos calcificados. No se observa derrame pleural. No se observa linfonodos mediastínicos aumentados de tamaño. Corazón de tamaño normal. Lesión hipondensa de cuerpo vertebral de T8 inespecífica que no se asocia a reacción perióstica ni partes blandas adyacente.
Impresión: Nódulos pulmonares de naturaleza indeterminada. Lesión hipodensa de T8 con aspecto de un hemangioma.